Hallazgos:
Árbol traqueo-bronquial principal permeable. Pulmones sin imágenes de condensación. Algunos pequeños nódulos pulmonares bilaterales calcificados, benignos. Moderado a severo enfisema pulmonar centrolobulillar, y en menor medida paraseptal, de predominio en lóbulos superiores. Superficies pleurales y pericardio sin alteraciones. No se observa derrame pleural. Corazón de tamaño normal. Aorta elongada y de calibre normal, con placas de ateroma marginales, algunas de superficie irregular hipodensas en la aorta descendente. Resto de los grandes vasos mediastínicos de trayecto y calibre normales. No se observa linfonodos mediastínicos ni hiliares aumentados de tamaño. Esqueleto torácico sin lesiones destructivas ni infiltrativas evidentes. Glándula tiroides no visualizada.

Impresión:
Examen sin evidencia de compromiso neoplásico intratorácico. Moderado a severo enfisema pulmonar. Ateromatosis aórtica.